TOMOGRAFÍA COMPUTADA DE TÓRAX

DESCRIPCIÓN DE HALLAZGOS:
Árbol traqueo-bronquial principal permeable. Pulmones adecuadamente insuflados, sin imágenes de condensación ni nódulos mayores de 5 mm. Superficies pleurales y pericardio sin alteraciones. Corazón de tamaño normal. Se evidencia defectos de llene centrales que comprometen todas las arterias segmentarias del lóbulo inferior derecho y la rama para el segmento basal posterior del lóbulo inferior izquierdo, con extensión ramas subsegmentarias. Resto de los grandes vasos mediastínicos de trayecto y calibre normales, en particular el tronco de la arteria pulmonar mide 25 mm de diámetro. Algunas placas ateromatosas aórticas marginales. Cámaras cardiacas de tamaño conservado, con relación VD/VI < 1. Calcificaciones en arterias coronarias. No se observa linfonodos mediastínicos aumentados de tamaño. Esqueleto torácico sin lesiones traumáticas ni infiltrativas evidentes. Pequeño nódulo hipodenso tiroideo derecho de 6 mm. Calcificaciones mamarias derechas.

IMPRESIÓN DIAGNÓSTICA:
Los hallazgos son compatibles con tromboembolismo pulmonar agudo segmentario de lóbulos inferiores. Sin evidencias de sobrecarga derecha. Examen sin evidencias de diseminación en el tórax de primario conocido. Ateromatosis aortocoronaria. Pequeño nódulo tiroideo derecho. Nota: Se informa a paciente para que acuda a un servicio de urgencias o a médico tratante.